Hallazgos:
Árbol tráqueo-bronquial principal permeable. Discreto engrosamiento de las paredes bronquiales. No se observa focos de condensación. Algunos pequeños nódulos y densidades nodulares centrolobulillares pulmonares bilaterales, la mayoría en vidrio esmerilado, el mayor de 7 mm en língula inferior (imagen 125). Grandes vasos mediastínicos de trayecto y calibre normal. No se observa derrame pleural ni neumótorax. Corazón de tamaño normal No se observa linfonodos mediastínicos aumentados de tamaño. No se observan imágenes óseas traumáticas o destructivas en esqueleto torácico

Impresión diagnóstica:
Pequeños nódulos y densidades nodulares pulmonares bilaterales en vidrio esmerilado, de naturaleza indeterminada, pudieran ser de origen inflamatorio. Se sugiere controlar.